INFORME DE TC DE TÓRAX
DESCRIPCIÓN DE HALLAZGOS: Vía aérea principal permeable. No se observan focos de condensación ni nódulos sospechosos. Superficies pleurales y pericardio sin alteraciones. Corazón de tamaño normal. Grandes vasos mediastínicos de trayecto y calibre conservados. Linfonodos mediastínicos e hiliares menores a 10 mm. Arcos anteriores de 5º y 6º con fracturas no desplazadas, con signos de consolidación en evolución, no impresionan en hueso patológico. Resto de esqueleto torácico sin lesiones de aspecto agresivo ni traumático.
IMPRESIÓN: Fracturas costales izquierdas con signos de consolidación en evolución.